TOMOGRAFÍA COMPUTADA DE TÓRAX
ANTECEDENTES CLÍNICOS: CA pulmonar operado el año 2015. Control. Se cuenta con tomografía de septiembre del presente año para comparar.
HALLAZGOS: Tráquea y bronquios permeables, de calibre conservado. La pequeña opacidad nodular superior derecha descrita previamente no presenta cambios. Han aparecido algunas opacidades pequeñas peribronquiales en vidrio esmerilado en el lóbulo superior derecho, mal delimitadas. No se identifican lesiones nodulares sólidas. Cambios quirúrgicos de lobectomía inferior izquierda. Superficies pleurales normales, sin derrame. Aorta torácica y arteria pulmonar de calibre conservado. Corazón de tamaño normal. No se observan adenopatías mediastínicas o hiliares. Linfonodos cervicales inferiores y axilares normales. Estructura ósea sin lesiones destructivas.
IMPRESIÓN DIAGNÓSTICA: Examen sin hallazgos sugerentes de recidiva o diseminación en el tórax. Pequeñas opacidades peribronquiales en vidrio esmerilado en el lóbulo superior derecho inespecíficas, con mayor probabilidad inflamatorias.